INFORME DE TC DE TÓRAX
HALLAZGOS: Examen técnicamente adecuado, con buena opacificación de la arteria pulmonar y sus ramas. No se observan defectos de llene en el árbol arterial pulmonar compatibles con trombos. Tronco de la arteria pulmonar de 25 mm de diámetro. Cámaras cardiacas de tamaño conservado, con relación VD/VI < 1. Aorta toracica de calibre normal, con placas de ateroma. Resto grandes vasos mediastínicos sin alteraciones. No se observan linfonodos mediastínicos aumentados de tamaño. Superficies pleurales y pericardio sin alteraciones. Árbol traqueo-bronquial principal permeable. Pulmones adecuadamente insuflados, sin imágenes de condensación ni nódulos mayores de 3 mm. Imagen quística en el segmento apicoposterior del LSI de 9 mm. Tenues opacidades en vidrio esmerilado en el segmento lingular, inespecificas. Esqueleto torácico sin lesiones traumáticas ni infiltrativas evidentes. En imágenes de abdomen superior se observa colelitiasis, bazo accesorio de 10 mm y quistes renales derechos de hasta 12 mm.
IMPRESIÓN DIAGNÓSTICA: Examen sin evidencias de tromboembolismo pulmonar. Imagen quística en el segmento apicoposterior del LSI, inespecifica. Tenues opacidades en vidrio esmerilado en el segmento lingular, inespecificas. Colelitiasis. Quistes renales derechos.